Descripción de hallazgos:
Adecuado contraste de arteria pulmonar y ramas principales, sin defectos de llene sugerentes de trombos. El tronco de la arteria pulmonar mide 43 mm (previamente medía 46 mm.). Pequeño defecto de llene en vena yugular interna izquierda sugerente de trombo. Vena cava superior izquierda persistente drenando al seno coronario. Pequeña vena braquio cefálica izquierda permeable, con drenaje al cayado de la vena ácigos. Drenaje venoso pulmonar anómalo de los segmentos posteriores del lóbulo superior derecho hacia el aspecto posterior de la vena cava superior, por sobre la arteria pulmonar derecha. Material de hemostasia adyacente a vena cava superior. Drenaje venoso pulmonar del lóbulo medio y lóbulo inferior derecho con paso filiforme hacia la aurícula izquierda, aunque permeable. Corazón aumentado de tamaño, con crecimiento de las cavidades derechas. Como variante, la arteria circunfleja nace del seno coronario derecho, y tiene un trayecto retroaórtico. Mínima cantidad de líquido pericárdico. Vía aérea principal permeable. Ha disminuido de tamaño el foco de condensación descrito previamente en el lóbulo superior derecho y los signos de edema intersticial. Derrame pleural derecho de leve menor cuantía. Patrón de atenuación en mosaico pulmonar bilateral, con algunas densidades nodulares centro-lobulillares bilaterales. Alambres de esternotomía continuos, con estrecho contacto de la arteria pulmonar y las cavidades derechas desde la tercera asa hacia caudal. Electrodos epicárdicos.

Impresión diagnóstica:
Control de CIA operada, con signos de hipertensión pulmonar. Drenaje venoso pulmonar anómalo de lóbulo medio y lóbulo inferior derechos corregido, con estenosis de la anastomosis. Pequeño drenaje venoso pulmonar anómalo del lóbulo superior derecho. Foco de condensación pulmonar derecho y edema intersticial derecho en disminución. Vena cava superior izquierda persistente. Posible trombo de aspecto agudo en vena yugular interna izquierda.